Tomografía computada de tórax

Hallazgos:
Tráquea y bronquios principales permeables y de calibre normal. No se observan nódulos pulmonares. En el parénquima persiste un compromiso intersticial de similares características al visualizado en estudio previo. No se observan evidencias de progresión ni aparición de otras lesiones. Superficies pleurales normales, sin derrame. Grandes vasos de calibre conservado. El tronco de la arteria pulmonar mide 2.3 cm. Corazón de tamaño normal. No se observan linfonodos hiliares o mediastínicos aumentados de tamaño. Dilatación del esófago, con contenido líquido y gas en su interior.

Impresión:
Enfermedad pulmonar intersticial secundaria a colagenopatía, sin variaciones significativas al comparar con estudio anterior. Dilatación esofágica.